Tomografía computada de tórax

Hallazgos:
Artefacto de movimiento e hipoinsuflación que limita parcialmente el examen. Tráquea y bronquios principales permeables. Engrosamiento septal liso difuso y algunas opacidades en vidrio esmerilado parcheado bilateral, de aspecto congestivo. También se identifica engrosamiento septal subpleural del segmento anterior del lóbulo superior izquierdo y de la língula. Asocia a aumento del grosor y atenuación de las partes blandas de la región pectoral izquierda adyacente. Patrón de atenuación en mosaico, con algunas áreas de atrapamiento aéreo, con aparente disminución del calibre de los vasos. No se observan nódulos pulmonares mayores 6 mm ni focos de condensación. Derrame pleural moderado bilateral, con atelectasias de segmentos basales de ambos lóbulos inferiores. Corazón aumentado de tamaño, con marcada dilatación de cavidades derechas, en particular de la aurícula. Calcificaciones en vasos coronarios. Defecto de llene apical en orejuela derecha que puede corresponder a artefacto de flujo o menos posiblemente a un trombo. Leve derrame pericárdico. Tronco de la arteria pulmonar de calibre normal, sin evidencias de trombos en sus ramas principales. Grandes vasos mediastínicos de calibre conservado. Algunas placas ateromatosas aórticas parcialmente calcificadas. No se identifican adenopatías mediastínicas ni axilares. Cambios degenerativos de la columna dorsal. No se identifican lesiones óseas destructivas ni infiltrativas evidentes. Cambios de la densidad y del trabeculado óseo esternoclavicular izquierdo, posiblemente post actínicos. En el segmento visible del abdomen se observa líquido libre la cavidad peritoneal y dilatación de las venas cava inferior y suprahepáticas.

Impresión:
Signos de edema pulmonar agudo en evolución. Moderado derrame pleural bilateral y leve pericárdico Cardiomegalia con predominio de cavidades derechas. Ateromatosis aortocoronaria. Signos de enfermedad de la vía aérea pequeña. Cambios de aspecto post actínico pulmonares y esternoclaviculares izquierdos. Ascitis.